Tomografía computada de tórax

Antecedentes:
Sospecha de cáncer de esófago, cáncer renal. No se cuenta con exámenes previos.

Descripción de hallazgos:
Vía aérea principal permeable. No se observa focos de condensación. Opacidad en banda retráctil en el segmento posterior del lóbulo superior derecho, de aspecto cicatricial. Nódulo sólido parcialmente calcificado de 13 mm en el segmento posterior del lóbulo superior derecho y otros pequeños nódulos también calcificados en el lóbulo superior derecho, benignos. Nódulo subpleural de 3 mm en el segmento superior del lóbulo inferior derecho (imagen 265). Nódulo de 4 mm en el segmento basal lateral del lóbulo inferior derecho (imagen 400). Nódulo sólido de 10 mm en la língula (imagen 272). No se observa derrame pleural. Superficies pleurales lisas. Aumento de calibre de la aorta ascendente hasta 42 mm. Calcificaciones parietales aórticas. Corazón de tamaño normal. Calcificaciones en el trayecto de las arterias coronarias y en el plano valvular aórtico. Linfonodos mediastínicos e hiliares de tamaño normal. Pequeña hernia hiatal por deslizamiento y engrosamiento parietal concéntrico del esófago distal, sin alteraciones del tejido circundante. Esqueleto torácico sin lesiones infiltrativas. Secuelas de fracturas de séptimo y octavo arcos costales anteriores derechos.

Impresión:
Engrosamiento parietal del esófago distal que pudiera ser de origen neoplásico. Nódulos pulmonares bilaterales de naturaleza indeterminada. Ateromatosis aortocoronaria. Dilatación de aorta ascendente.